TOMOGRAFÍA COMPUTADA DE TÓRAX

DESCRIPCIÓN DE HALLAZGOS:
Árbol traqueobronquial principal permeable. No se observan focos de condensación, ni han aparecido nódulos pulmonares de aspecto sospechoso. Sin derrame pleural. Grandes vasos mediastínicos de trayecto y calibre conservado. Corazón de tamaño normal, no se observa derrame pericárdico. Calcificación del anillo mitral. No han aparecido adenopatías hiliares o mediastínicas. No observo adenopatías hiliares, mediastínicas ni axilares por criterios de tamaño, pequeños linfonodos axilares y retroperctorales izquierdos permanecen sin variación. Tiroides aumentada tamaño, de aspecto heterogéneo. No han aparecido lesiones óseas de aspecto agresivo. Se ha instalado reservorio de quimioterapia en hemitórax derecho con catéter yugular y extremo distal en aurícula derecha.